TC DE TÓRAX

DESCRIPCIÓN DE HALLAZGOS:
Tráquea y bronquios permeable, de calibre conservado. Parénquima pulmonar sin focos de condensación ni nódulos sospechosos. Banda atelectásica basal izquierda. Superficies pleurales normales. Grandes vasos del mediastino de trayecto y calibre normal. Corazón de tamaño normal. No se observan adenopatías hiliares o mediastínicas. No se identifican lesiones óseas.

IMPRESIÓN DIAGNÓSTICA:
Examen sin hallazgos sugerentes de diseminación de su enfermedad en el tórax.